Informe de TC de tórax

Hallazgos:
Se realiza adquisición helicoidal desde los ápices a las bases pulmonares posterior a la administración del medio de contraste endovenoso. Se obtiene adecuada opacificación de la aorta tóraco abdominal y sus ramas principales. Aorta y ramas supra aórticas principales permeables, de calibre conservado, salvo una moderada estenosis focal de la vertebral izquierda. El anillo valvular aórtico mide 29 mm. La porción sinusal de la raíz aórtica mide 31 mm. La unión sinotubular mide 25 mm. La aorta ascendente mide 29 mm. de diámetro. La aorta descendente mide 17 mm. de diámetro. El tronco de la arteria pulmonar a nivel de la bifurcación mide 27 mm. de diámetro. Corazón de tamaño normal. No se identifica derrame pericárdico. No observo linfonodos mediastínicos mayores de 10 mm. Árbol traqueo bronquial principal permeable. En el parénquima pulmonar no observo focos de condensación ni nódulos. No observo derrame pleural ni neumotórax. El examen en ventana ósea no arroja hallazgos relevantes que consignar.

Impresión:
Moderada estenosis focal de la vertebral izquierda .